INFORME DE TC DE TÓRAX
HALLAZGOS: Árbol traqueo-bronquial principal permeable. Pulmones adecuadamente insuflados, sin imágenes de condensación, con una banda atelectásica subsegmentaria en el LII. Como variante anatómica se observa una cisura de la ácigos. Han aparecido algunas opacidades nodulares centrolobulillares en el segmento superior del LII inespecíficas-Superficies pleurales y pericardio sin alteraciones. Corazón de tamaño normal. Grandes vasos mediastínicos de trayecto y calibre normales. Catéter venoso yugular derecho con su extremo distal en vena cava superior. Persiste gran masa sólida que compromete la región cervical inferior, supraclavicular y la pared torácica anterolateral derecha, que engloba estructuras vasculares, cuyo diámetro actual es de 10 x 12 cm en sus ejes anteropsoterior. Arteria subclavia y axilar permeables de trayecto y calibre conservado. La masa supraclavicular izquierda se observa de leve menor tamaño que en estudio previo y con centro hipodenso sugerente de necrosis, así como la adenopatia yugular baja izquierda. No se observan nuevas adenopatías. Esqueleto torácico sin lesiones.
IMPRESIÓN: Atelectasia subsegmentaria basal izquierda. Gran masa de la región supraclavicular y pared torácica derecha, de leve menor tamaño que en examen previo.